Informe de TC de tórax

Antecedentes:
Obs neumonía.

Hallazgos:
Pulmones hipoinsuflados. Tráquea y bronquios permeables. Secreciones en la tráquea. Pequeño foco de condensación en el segmento superior del lóbulo inferior derecho. En la periferia se observan tenues opacidades nodulares centrolobulillares de aspecto inflamatorio. Banda atelectásicas y aumento de atenuación en vidrio esmerilado basal que impresionan en el contexto de la hipoinsuflación. No se observa derrame pleural. Aorta torácica de trayecto y calibre conservado. Corazón aumentado de tamaño y aumento de calibre del tronco de la arteria pulmonar. No se observan linfonodos mediastínicos o hiliares aumentados de tamaño.

Impresión:
Pequeño foco de condensación en el lóbulo inferior derecho que puede corresponder a neumonía.